Hallazgos: Examen técnicamente limitado por artefactos de movimiento y poca inspiración. No se observa signos de fibrosis pulmonar. Patrón de atenuación en mosaico en ambos pulmones, posiblemente secundario a hipoventilación pulmonar. En el segmento posterior del lóbulo superior derecho se observa un conglomerado de densidades centro lobulillares en árbol en brote, compatibles con bronquiolitis infecciosa. Banda atelectasica en el segmento anterior del lobulo superior izquierdo. Discreta dilatación y tortuosidad de arterias pulmonares centrales, lo que puede representar algún grado de hipertensión pulmonar. Bronquiectasias aisladas en el lobulo medio y lóbulo inferior izquierdo. Cardiomegalia leve a moderada. Ateromatosis calcica aortica y coronaria. Calcificación del anillo de la válvula mitral. Linfonodos mediastínicos discretamente aumentados de tamaño.